Hallazgos: Vía aérea principal permeable. No se observa imágenes de condensación. Enfisema pulmonar paraseptal y centrolobulillar bilateral. Algunas bronquiectasias quísticas en los segmentos basales del lóbulo inferior derecho. Pequeño nódulo subpleural basal posterior en el segmento basal posterior del lóbulo inferior derecho de 4 mm. No se observa derrame pleural ni neumotórax. Tronco de la arteria pulmonar de calibre normal. Aorta torácica permeable, con placas de ateroma parietales parcialmente calcificadas y una dilatación focal sacular a nivel del istmo. Como variante, la arteria vertebral izquierda se origina en el arco aórtico. Corazón de tamaño normal. Calcificaciones en arterias coronarias. Linfonodo periesofágico de 5 mm.
Impresión: Enfisema pulmonar. Bronquiectasias quísticas en lóbulo inferior derecho. Pequeño nódulo pulmonar derecho de naturaleza indeterminada. Ateromatosis cálcica aórtica y de arterias coronarias, con dilatación sacular focal del istmo aórtico.